Tomografía computada de tórax

Descripción de hallazgos:
Examen con adecuada opacificación de la arteria pulmonar y sus ramas. No observo defectos de llene compatible con trombos en el árbol arterial pulmonar y sus ramas segmentarias. Tronco de la arteria pulmonar mide 27 mm. Cardiomegalia de aspecto global, con adecuada relación entre VD/VI menor a 1. Moderada dilatación auricular derecha. Calcificaciones del anillo valvular mitral y válvula aórtica. Pericardio sin alteraciones. Grandes vasos mediastínicos sin alteraciones. Ateromatosis calcificada de la pared aórtica y de arteria coronaria izquierda. No se observan linfonodos mediastínicos aumentados de tamaño. Nódulos paraaórticos, el mayor de ellos a izquierda de 27 mm. Derrame pleural bilaterales de moderada cuantía asociado a atelectasias pasivas. Patrón de atenuación en vidrio esmerilado en ambos campos pulmonares distribuidos en posiciones de declive, asociado a discreto engrosamiento intersticial periférico y axial. No observo nódulos mayores de 4 mm. Esqueleto torácico sin lesiones destructivas. Bazo aumentado de tamaño, mide 15.2 cm de diámetro anteroposterior.. Quiste hepático del lóbulo izquierdo de aspecto simple.

Impresión diagnóstica:
Examen sin evidencias de tromboembolismo pulmonar agudo ni crónico. Signos de edema pulmonar intersticial, asociado a derrame pleural bilateral de moderada cuantía y atelectasias pasivas. Cardiomegalia global con leve dilatación de la aurícula derecha. Nódulos paraaórtico, que se sugiere estudio dirigido. Pueden corresponder a adenopatías, por lo que se sugiere descartar síndrome linfo proliferativo. Calcificaciones valvulares aórtica y mitral. Ateromatosis aórtica y de arteria coronaria izquierda. Esplenomegalia.